Antecedentes: Neoplasia gástrica.
Hallazgos: En el lóbulo superior derecho se observan cambios cicatriciales caracterizado por disminución de volumen en el segmento posterior y apical, con agrupación de estructuras broncovasculares y bronquiectasias. En el resto del parénquima se visualizan algunos bronquios paredes engrosadas y levemente dilatados, asociado a áreas de menor densidad que sugieren cambios obstructivos en la vía aérea. Escasas opacidades nodulares centrolobulillares basales izquierdas. En el lóbulo superior izquierdo se identifica un pequeño foco de atenuación en vidrio esmerilado inespecífico, con mayor probabilidad inflamatorio. Imágenes quísticas adyacentes a la superficie pleural basal derecha compatible con cambios fibrosos focalizadas a este nivel. No se observan focos de condensación o nódulos sospechosos. Superficies pleurales sin engrosamientos o derrame. Aorta torácica y arteria pulmonar de calibre conservado. Corazón de tamaño normal. No se observan adenopatías hiliares o mediastínicas. Linfonodos cervicales inferiores y axilares normales. Esófago distendido, con líquido contenido aéreo en su interior. Estructura ósea sin lesiones destructivas o infiltrativas.
Impresión: Examen sin hallazgos sugerentes de diseminación en el tórax. Secuelas parenquimatosas y bronquiales en el lóbulo superior derecho con bronquiectasias a este nivel. Signos de obstrucción bronquial de la vía aérea distal, con algunos cambios inflamatorios asociados. Cambios fibrosos focalizados en la base del hemitórax derecho.